INFORME DE TC DE TÓRAX
DESCRIPCIÓN DE HALLAZGOS: Árbol traqueo-bronquial principal permeable. Estabilidad de los nódulos sólidos bilaterales. No han aparecido nuevos nódulos. No se identifica focos de condensación. Superficies pleurales y pericardio sin alteraciones. Corazón de tamaño normal. Grandes vasos mediastínicos de trayecto y calibre normales. No se observan linfonodos mediastínicos aumentados de tamaño. Esqueleto torácico sin lesiones traumáticas ni infiltrativas evidentes.
IMPRESIÓN DIAGNÓSTICA: Control de Ca de tiroides con nódulos pulmonares bilaterales sin cambios.